INFORME DE TC DE TÓRAX
HALLAZGOS: Tráquea y bronquios principales permeables. Pulmones poco insuflados, bandas parenquimatosas, opacidad reticular y retracción, sugerente de cambios fibrosos localizados en relación al lóbulo medio e inferior derechos, no evidentes en estudio previo. Nódulo ovalado, bien delimitado del lóbulo inferior derecho de 10 x 5 mm (imagen 78) que no era evidente en estudio previo. No se demuestran ganglios en mediastino mayores de 10 mm. Signos de esofagectomía y receso gástrico, engrosamiento inespecífico a nivel de plano de sutura. Derrame pericárdico laminar. Leve cardiomegalia.
IMPRESIÓN: Nódulo pulmonar derecho no presente estudio previo, y cambios fibrosos del lóbulo inferior derecho y lóbulo medio, tampoco evidentes en dicho estudio. Engrosamiento inespecífico en relación al área de anastomosis de estómago ascendido. Cardiomegalia, leve derrame pericárdico.